Tomografía computada de tórax

Hallazgos:
La evaluación del parénquima pulmonar limitada por artefacto de movimiento respiratorio. No observo focos de consolidación. No observo masas pulmonares. En el mediastino hay adenopatías para traqueales superiores, inferiores, subcarinales, que miden hasta 12 mm, y en la región subcarinal son confluentes. La aorta torácica presenta importantes cambios ateromatosos con placas de superficie irregular en el segmento descendente. Corazón de tamaño levemente aumentado, con un infarto adelgazado y dilatación aneurismática de la pared inferior en el tercio basal. No hay derrame pleural ni derrame pericárdico. Extensa calcificaciones de las arterias coronarias. Fractura flexo compresiva con cifosis localizada a nivel del cuerpo vertebral D11.

Impresión:
Abundantes adenopatías mediastínicas compatibles con síndrome linfo proliferativo. Ateromatosis aorto coronaria, signos de un infarto secuelado de pared inferior en tercio basal. Fractura flexo compresiva dorsal baja.